Informe de TC de tórax
Hallazgos: Árbol traqueo bronquial principal permeable. En el parénquima pulmonar se visualiza numerosos nódulos, de distintos tamaños, no calcificados, distribuidos al azar en ambos campos pulmonares. Los nódulos de mayor tamaño corresponden a un nódulo de 8 mm del segmento medial del lóbulo medio, un nódulo de 7.9 mm en la región central de la língula, nódulo de 9 mm del segmento superior del lóbulo inferior izquierdo, nódulo subpleural de 10 mm del segmento lingular inferior, un nódulo de 9.2 mm en el segmento antero medial del lóbulo inferior izquierdo y otro nódulo más caudal en este mismo segmento de 13.5 mm, segmento basal posterior de este mismo lóbulo, un nódulo de 13.5 mm. Derrame pleural a derecha, de moderada a severa cuantía, cuya densidad espontánea es similar al agua y su valoración se encuentra limitada puesto que no se usó contraste endovenoso, atelectasia pasiva de los segmentos basales del lóbulo inferior derecho. No observo adenopatías mediastínicas. Corazón de tamaño normal, calcificaciones del plano valvular aórtico, de carácter moderado. No hay alteraciones pericárdicas. Se observa múltiples fracturas costales consolidadas a derecha, y algunas imágenes escleróticas de arcos costales, que pudiesen corresponder a lesiones secundarias óseas.
Impresión: Múltiples implantes secundarios pulmonares bilaterales. Derrame pleural derecho, atelectasia asociada. Múltiples fracturas costales consolidadas a derecha.